TOMOGRAFÍA COMPUTADA DE TÓRAX

HALLAZGOS:
Vía aérea principal permeable. Leve engrosamiento de las paredes bronquiales en lóbulos inferiores. Algunas opacidades peribronquiales nodulares en ambos campos pulmonares, que pueden ser de origen inflamatorio. Tenues opacidades en vidrio esmerilado peribroncovasculares y engrosamiento de septos hacia lóbulos superiores. No se observa derrame pleural ni neumotórax. Grandes vasos mediastínicos de trayecto y calibre conservados, con algunas placas de ateroma parcialmente calcificadas parietales aórticas. El tronco de la arteria pulmonar mide 31 mm. Corazón levemente aumentado de tamaño. No se observa linfonodos mediastínicos ni hiliares mayores de 10 mm. Pequeñas hernias diafragmáticas posteriores bilaterales con contenido adiposo. Nódulo hipodenso renal izquierdo de 42 mm, que puede corresponder a quiste.

IMPRESIÓN:
Pequeño focos nodulares perobronquiales, posiblemente de naturaleza inflamatoria, se sugiere controlar evolución. Aumento de calibre de la arteria pulmonar. Cardiomegalia leve y engrosamiento de septos sugerente de congestión pulmonar. Ateromatosis cálcica aórtica.